Tomografía computada de tórax

Descripción de hallazgos:
Árbol tráqueo-bronquial principal permeable. Pulmones hipoinsuflados, con bandas atelectásicas apicales y basal derecha asociada a bronquiectasias cilíndricas y algunas densidades centrolobulillares que pueden indicar impactación mucosa de la vía aérea pequeña. También se observa bronquiectasias cilíndricas en el lobulo superior izquierdo, con zonas de mayor transparencia posiblemente por atrapamiento aéreo. No se observan sombras de condensación. Nódulo pulmonar de 2 mm del segmento apical del lóbulo superior derecho, otro de 4 mm en el segmento superior del lóbulo inferior derecho y uno paracisural derecho de 2 mm. Dos nódulos pulmonares de 3 mm en el segmento ápicoposterior del lóbulo superior izquierdo y uno de 2 mm en el segmento superior del lóbulo inferior izquierdo. No se observa derrame pleural. No se observa linfonodos mediastínicos aumentados de tamaño. Corazón de tamaño normal. Calcificaciones de la arteria coronaria izquierda. Grandes vasos mediastínicos de calibre normal. Aorta torácica elongada con calcificaciones parietales

Impresión:
Atelectasias cicatriciales en el pulmon derecho. Pequeños nódulos pulmonares de naturaleza indeterminada.